Hallazgos:
Traquea y bronquios principales permeables, de calibre conservado. En parénquima pulmonar se identifican múltiples focos parcheados de relleno alveolar y focos con densidad en vidrio esmerilado, de distribución al azar y con predominio a derecha. En ambas bases pulmonares se observa también zonas focales de patron reticular con bronquiolectasias lo que sugiere algún grado de organización. Leve derrame pleural derecho. Aorta discretamente dilatada en forma difusa, con placas ateromatosas calcificadas en vasos supra articos, arco aortico y arterias coronarias. Adenopatías mediastinicas pretraqueales, para esofágicas y en ventana aorto pulmonar de hasta 11 mm. de diámetro menor. Corazón de tamaño normal. Pericardio sin alteraciones. Esqueleto torácico sin lesiones. Nódulos hipodensos tiroideos bilaterales, el mayor a izquierda de 14 mm. Incidentalmente se observa adenopatías en ligamento gastro hepático de hasta 10 mm. de diámetro mayor.

Impresión:
Enfermedad pulmonar multifocal, posiblemente de naturaleza infecciosa. Leve derrame pleural derecho. Adenopatías mediastinicas. Nódulos tiroideos bilaterales.